TC DE TÓRAX
HALLAZGOS: Árbol traqueo-bronquial principal permeable. No se observa imágenes de condensación ni nódulos de aspecto sospechoso. No se observa derrame pleural. Corazón de tamaño normal. No se observa derrame pericárdico. Grandes vasos mediastínicos de trayecto y calibre conservados. No se observa linfonodos mediastínicos aumentado de tamaño. Esqueleto torácico sin evidencia de lesiones óseas infiltrativas ni destructivas. Clips quirúrgicos en lecho vesicular. Signos de hemitiroidectomía derecha.
IMPRESIÓN: Examen sin hallazgos de significado patológico.